TC de tórax

Hallazgos:
Vía aérea principal permeable. No se observa imágenes de condensación ni nódulos sospechosos. No se aprecia derrame pleural. Corazón de tamaño normal. No se observa derrame pericárdico. Grandes vasos mediastínicos permeables, de calibre normal. El tronco de la arteria pulmonar mide 26 mm. Ateromatosis aórtica calcificada. No se observan linfonodos mediastínicos ni axilares mayores de 10 mm. No se identifican lesiones óseas traumáticas ni destructivas. Cambios post quirúrgicos de mastectomía izquierda. Dos catéteres venosos centrales derechos, uno de inserción periférica con extremo en la unión cavo atrial y otro yugular con extremo en vena cava superior, este presenta un pequeño loop en el lumen yugular.

Impresión:
Ateromatosis aórtica.